TC de tórax

Hallazgos:
Cambios postquirúrgicos de revascularización miocárdica, con osteotomía esternal vertical con alambres quirúrgicos continuos. No se observan signos de osteolisis esternal ni dehiscencia. El plano cutáneo y celular subcutáneo superficial se observa discontinuo (71 mm) a nivel del tercio inferior del cuerpo esternal y el xifoides, con una profundidad de hasta 6 mm y con aumento de atenuación del tejido adyacente, sin contacto con el plano profundo. No se identifican colecciones líquidas. Corazón de tamaño normal. Grandes vasos mediastínicos permeables y de calibre conservado. Anterior a éstos se observa una leve cantidad de líquido sin pared delimitada, con densidad hemática de 29 x 37 x 20 mm, impresiona postquirúrgico. Ateromatosis del arco aórtico y del origen de los vasos supraaórticos. No se identifican adenopatías mediastínicas, neumomediastino ni colecciones. Tráquea y bronquios principales permeables. Atelectasias bibasales subsegmentarias. No se observa derrame pleural, condensaciones ni nódulos sospechosos. No se observan lesiones óseas traumáticas ni destructivas. Finos electrodos epicárdicos.

Impresión:
Solución de continuidad de los planos cutáneo y subcutáneo superficial de la pared torácica preesternal, sin compromiso de los planos profundos.